TC DE TÓRAX

HALLAZGOS:
Árbol tráqueo-bronquial principal permeable. En bronquio subsegmentario apical derecho se observa imagen densa puntiforme intraluminal compatible con coágulo. Tenues áreas de opacidades en vidrio esmerilado predominantemente en LSD. Nódulo de 3 mm en segmento apicoposterior de LSI. Leve enfisema centrolobulillar en lóbulos superiores. Grandes vasos mediastínicos de trayecto y calibre normal. Dilatación de arterias bronquiales. No se observa derrame pleural. Se observan algunos linfonodos mediastínicos aumentados de tamaño, de morfológia consevada con hilio graso y algunas calcificaciones, el mayor de 16 mm paratraqueal inferior Corazón de tamaño normal.

IMPRESIÓN DIAGNÓSTICA:
Áreas en vidrio esmerilado compatibles con focos de hemorragia alveolar. Enfisema pulmonar leve. Nodulo pulmonar de naturaleza indeterminada.